TC de tórax
Hallazgos: Árbol tráqueo-bronquial principal permeable. Pequeño divertículo traqueal posterior derecho. Grandes vasos mediastínicos de trayecto y calibre normal. Calcificaciones finas del arco aortico. Pulmones bien insuflados, sin imágenes de condensación. Pequeños nódulos subpleurales de aspecto benigno. No se observa derrame pleural. No se observa linfonodos mediastínicos aumentados de tamaño. Corazón de tamaño normal.
Impresión: Examen sin hallazgos significativos.